INFORME DE TC DE TÓRAX
HALLAZGOS: Extenso derrame pleural derecho. Ocupación del lumen del bronquio intermedio por material hipodenso. Condensación y atelectasia global del lóbulo medio e inferior derecho, sin broncograma aéreo. Calcificaciones en el espesor del lóbulo inferior derecho. Imágenes sospechosas de engrosamiento pleural a derecha (evaluacion limitada de la pleura por tratarse de examen sin medio de contraste endovenoso). Presenta un lóculo paramediastinico superior. Finas bandas atelectásicas basales izquierdas. Derrame pleural izquierdo laminar. Derrame pericárdico laminar. Calcificaciones parietales aorticas y en territorio de arterias coronarias. Ascitis. Calcificaciones parietales en vesicula biliar.